INFORME DE TC DE TÓRAX
HALLAZGOS: Árbol traqueo-bronquial principal permeable. No se observa imágenes de condensación ni nódulos. Superficie pleural y pericardio sin alteraciones. Corazón de tamaño normal. Grandes vasos de calibre y trayecto normales. No se observa linfonodos mediastínicos aumentados de tamaño. Esqueleto torácico sin lesiones traumáticas sin infiltrativas evidentes.
IMPRESIÓN: Examen sin hallazgos patológicos.